Informe de TC de tórax

Hallazgos:
Adecuada opacificación de la arteria pulmonar y de sus ramas, identificándose un defecto de llenado central en una rama de la arteria pulmonar hacia el segmento anterior del lóbulo superior derecho. Tronco pulmonar de 27 mm de diámetro. Corazón de tamaño normal, con inversión de la relación VD/VI. Calcificaciones coronarias. Pericardio fino. Aorta torácica de calibre normal, con placas de ateroma calcificadas. Extensas opacidades en vidrio esmerilado, peribronquiales y subpleurales, de todos los lóbulos pulmonares y condensaciones en las porciones dependientes de los lóbulos inferiores. No se observa derrame pleural. Adenopatías paratraqueal derecha e hiliar derecha de hasta 12 mm. Esqueleto tóracico sin lesiones traumáticas ni destructivas. Tubo traqueal con extremo a 46 mm de la carina. Catéter venoso de inserción periférica derecho y catéter venoso central derecho, con extremos en vena cava superior. Sonda nasogástrica avanzada a estómago.

Impresión:
Tromboembolismo pulmonar subsegmentario de la rama de la arteria pulmonar hacia en el segmento anterior del LSD, con algunos signos de sobrecarga de cavidades derechas. Condensaciones y focos de vidrio esmerilado bilaterales, en contexto de neumonía viral multifocal. Adenopatías mediastínica e hiliar derecha, inespecíficas. Ateromatosis aortocoronaria